Descripción de hallazgos:
Árbol traqueo-bronquial principal permeable. Pulmones bien insuflados, sin imágenes de condensación. No se observa derrame pleural. Grandes vasos mediastínicos de trayecto y calibre normales. Corazón de tamaño normal. No se observa derrame pericárdico. Linfonodos mediastínicos de tamaño conservado. Esqueleto torácico sin alteraciones significativas.

Impresión diagnóstica:
Sin variación significativa. INFORME PACIENTE PROTOCOLO SEGÚN RECIST LESIONES TARGET no hay. LESIONES NO TARGET no hay. LESIONES NUEVAS No hay